Tomografía computada de tórax
Hallazgos: Árbol tráqueo-bronquial principal permeable, con secreciones en el lumen de la tráquea y bronquios fuentes. No se observa focos de condensación. Atelectasias subsegmentarias en el lóbulo medio. Nódulo solido de 7 mm, de bordes bien definidos, con calcificación central en el segmento ápico-posterior del lóbulo superior izquierdo (imagen 58). Pequeño nódulo de 3 mm en el segmento anterior del lóbulo superior derecho (imagen 59) Superficies pleurales y pericardio sin alteraciones. Corazón de tamaño normal. Aorta y arterias pulmonares de configuración y tamaño habitual. Calcificaciones parietales aórticas. No se observa linfonodos hiliares ni mediastínicos mayores de 10 mm. Pequeños nódulos hipodensos tiroideos derechos. Esqueleto torácico sin lesiones destructivas. Espondilosis multisegmentaria. Nódulo de baja densidad en relación a la glándula suprarrenal derecha de 20 mm.
Impresión diagnóstica: Nódulo pulmonar en el lóbulo superior izquierdo de aspecto benigno. Ateromatosis cálcica aórtica. Nódulo suprarrenal derecho, que puede corresponder a adenoma.